INFORME DE TC DE TÓRAX
HALLAZGOS: Árbol traqueo-bronquial principal permeable. Tubo endotraqueal con su extremo a 40 mm de la carina. Moderado derrame pleural bilateral, mayor a derecha, asociado a atelectasia de ambos lóbulos inferiores, de mayor cuantía que en examen previo. Área de opacidad en vidrio esmerilado de 24 mm de diámetro mayor en el segmento anterior del LSD, no visualizada en examen previo. Grandes vasos mediastínicos sin alteraciones. Catéter venoso central yugular izquierdo con su extremo en aurícula derecha. Corazón de tamaño normal. Pericardio sin alteraciones. Adenopatías prevasculares, subcarinales, de cadena mamaria interna, paracardiacas derechas y yuxtadiafragmaticas bilaterales sin cambios significativos respecto a examen previo Sonda enteral avanzada hasta el fondo gástrico. Esqueleto torácico sin lesiones.
IMPRESIÓN: Moderado derrame pleural bilateral, mayor a derecha, asociado a atelectasia de ambos lóbulos inferiores, de mayor cuantía que en examen previo. Área de opacidad en vidrio esmerilado en el segmento anterior del LSD, no visualizada en examen previo. Adenopatías mediastínicas bilaterales sin cambios significativos respecto a examen previo